Informe de TC de tórax
Hallazgos: Tráquea y bronquios principales permeables. En el lóbulo superior derecho se observan dos pequeños nódulos pulmonares no mayores de 2 mm. Engrosamiento de paredes bronquiales en las regiones medias de ambos lóbulos superiores, de aspecto residual. No se observan focos de condensación ni signos de enfermedad intersticial. Ateromatosis aórtica y de arterias coronarias. El corazón impresiona aumentado de tamaño. Catéter venoso con extremo en aurícula. No se observan linfonodos hiliares o mediastínicos aumentados de tamaño.
Impresión diagnóstica: Estudio de diseminación de Ca renal. Dos pequeños nódulos pulmonares en lóbulo superior derecho, de aspecto tomográfico indeterminado.